TC de tórax

Descripción de hallazgos:
Árbol tráqueo-bronquial principal permeable. Grandes vasos mediastínicos de trayecto y calibre normal. Placas ateromatosas calcificadas en paredes aorticas. Cateter de quimioterapia con su extremo distal en vena cava superior. Pulmones bien insuflados, sin sombras de condensación. Nódulo periférico de 3 mm en el segmento anterior del LSD. Nódulo periférico de 6 mm en el segmento superior del LID adosado a la superficie pleural.. Nódulo periférico de 5 mm en el segmento basal posterior del LID. No se observa derrame pleural. No se observa linfonodos mediastínicos aumentados de tamaño. Corazón de tamaño normal. Pectus excavatum.

Impresión diagnóstica:
Pequeños nódulos pulmonares de naturaleza indeterminada